TOMOGRAFÍA COMPUTADA DE TÓRAX

HALLAZGOS:
Vía aérea principal permeable. Atelectasias subsegmentarias bibasales. Pequeño quiste de 5 mm en lóbulo superior derecho, sin cambios. No se observa focos de condensación ni nódulos pulmonares sospechosos. No hay evidencia de derrame pleural ni pericárdico. Corazón de tamaño normal. Grandes vasos mediastínicos de calibre conservado. No se identifican adenopatías mediastínicas. Fractura antigua del aspecto posterior del cuarto arco costal derecho. Adenopatía paratraqueal inferior derecha de hasta 12 mm, de aspecto inespecífico. Fractura costal antigua en el 4to arco posterior derecho.

IMPRESIÓN:
Atelectasias subsegmentarias bibasales. Fractura antigua del 4to arco costal derecho.